Hallazgos:
Examen limitado por artefacto de movimiento respiratorio. Adecuada opacificación de arteria pulmonar sus ramas. No se identifican defectos de llene sugerentes de trombos. Tronco de la arteria pulmonar y sus ramas dilatadas, el tronco mide 44 mm. Cámaras cardíacas de tamaño aumentado, principalmente a derecha, con relación VD/VI >1. Prótesis de válvula mitral. Grandes vasos mediastínicos de trayecto conservado. Aorta sin dilataciones aneurismáticas. Ateromatosis aórtica, coronaria y troncos supra-aórticos no se observa linfonodos mediastínicos aumentado de tamaño. Superficies pleurales y pericárdicas sin alteraciones significativas. Árbol traqueo-bronquial principal permeable. Múltiples opacidades en vidrio esmerilado difusas, en todos los lóbulos pulmonares principalmente las bases, con distribución periférica y peribroncovascular, con predominio peribroncovascular, con tenue engrosamiento septal. No se observan focos de condensación.Bandas atelectásicas en todos lóbulos pulmonares, con predominio en ambas bases. Atelectasia subsegmentaria en segmento basal posterior derecho. Alambres de esternotomía continuos. Se observa elemento de sutura metálico adyacente a del tercer alambre. Esqueleto torácico sin lesiones agresivas. Hígado de bordes romos. Dilatación de la vena cava inferior y las venas hepáticas, secundarias a insuficiencia cardíaca congestiva. Porción visible de vesícula con cálculos en su interior. En las porciones evaluables del riñón derecho se observa una lesión de aspecto quística en polo inferior. Hernia hiatal moderada, con ascenso parcial del estómago. Hernia en línea medio supra umbilical con contenido adiposo y ascitis, sin signos de complicación.

Impresión:
Examen sin evidencias de tromboembolismo pulmonar. Hallazgos inespecíficos para neumonía COVID-19, por lo que se debe incluir este y otros diagnósticos diferenciales, tales como edema pulmonar. Cardiomegalia, con dilatación principalmente de cavidades derechas. Dilatación del tronco de la arteria pulmonar, probablemente secundaria a hipertensión pulmonar. Ateromatosis aórtica, coronaria y de troncos supraaórticos. Insuficiencia cardíaca con signos de congestión hepática. Colelitiasis. Lesión de aspecto quístico en el polo inferior del riñón derecho. Hernia hiatal moderada. Hernia en línea medio supra umbilical, sin signos de complicación.